TC de tórax

Descripción de hallazgos:
Árbol tráqueo-bronquial principal permeable. No se observa imágenes de condensación. No han aparecido nódulos pulmonares sospechosos. Pequeños nódulos sólidos menores de 3 mm en lóbulos superiores, sin cambios, benignos. Grandes vasos mediastínicos de calibre y trayecto conservado. Escasas placas de ateroma parietales en arteria subclavia izquierda y aorta descendente. Superficies pleurales y pericárdica sin alteraciones. Corazón de tamaño normal. No se observa linfonodos mediastínicos mayores de 10 mm. No se observa lesiones óseas destructivas del esqueleto torácico. Pequeño nódulo tiroideo hipodenso en el istmo de 4 mm.

Impresión diagnóstica:
Examen sin evidencia de diseminación torácica.